Tomografía computada de tórax

Hallazgos:
Examen técnicamente adecuado, con buena opacificación de la arteria pulmonar y sus ramas. Pequeño defecto de llene lineal en la arteria interlobar derecha. Resto de las ramas segmentarias sin defectos de llene sugerente de trombosis. No se observan otros defectos de llene en el árbol arterial pulmonar . Tronco de la arteria pulmonar de 29mm de diámetro. Cámaras cardiacas de tamaño conservado, con relación VD/VI < 1. Grandes vasos mediastínicos sin alteraciones. No se observan linfonodos mediastínicos aumentados de tamaño. Derrame pleural derecho leve. Pericardio sin alteraciones. Árbol traqueo-bronquial principal permeable. Pulmones adecuadamente insuflados, sin imágenes de condensación ni nódulos. Atelectasias subsegmentarias bibasales. Fractura antigua del arco posterior de la tercera costilla izquierda, con signos de consolidación avanzada.

Impresión:
Dudoso defecto de llene en la arteria interlobar derecha, que puede corresponder a un trombo parcial o de origen artefactual. Se sugiere controlar. Leve derrame pleural derecho.